TC DE TÓRAX
HALLAZGOS: Artefactos de movimiento e hipoinsuflación. Tráquea y bronquios principales permeables. Moderado derrame pleural derecho, de densidad líquida, asociado a discreto engrosamiento del intersticio lobar inferior ipsilateral y atelectasias subsegmentarias basales derechas. No se identifican engrosamientos nodulares pleurales evidentes ni signos de loculación. No se observan imágenes de condensación ni nódulos pulmonares sospechosos mayores de 5 mm. Corazón aumentado tamaño. Calcificaciones en arterias coronarias. Leve derrame pericárdico. Aorta de calibre normal, con calcificaciones parietales y del plano valvular aórtico. Leve dilatación del tronco la arteria pulmonar, que mide 32 mm. Troncos vasculares supraaórticos permeables, de calibre normal, con calcificaciones parietales en arterias subclavias. No se observan linfonodos mediastínicos mayores a 10 mm. Fracturas consolidadas de arcos costales anteriores derechos. Edema del plano celular subcutáneo de la pared toracoabdominal, mayor a derecha. En segmentos visibles del abdomen se observa ascitis y la vesícula biliar no distendida, con edema parietal.
IMPRESIÓN: Moderado derrame pleural derecho y leve pericárdico. Ateromatosis aortocoronaria y de vasos supraaórticos. Cardiomegalia. Cambios de aspectos edematosos de la pared vesicular, de la pared toracoabdominal y ascitis.